INFORME DE TC DE TÓRAX

HALLAZGOS:
Examen técnicamente adecuado, con buena opacificación de la arteria pulmonar y sus ramas. No se observan defectos de llene en el árbol arterial pulmonar compatibles con trombos. Tronco de la arteria pulmonar de 27 mm de diámetro. Cámaras cardiacas de tamaño conservado, con relación VD/VI < 1. Como variante anatómica se observa un origen común del troncobraquiocefalico y la carótida común izquierda. Tenue ateromatosis aortica. No se observan linfonodos mediastínicos aumentados de tamaño. Pericardio sin alteraciones. Árbol traqueo-bronquial principal permeable. Engrosamiento pleural en el tercio medio superior del hemitórax derecho, probablemente residual. Derrame pleural moderado a derecha, asociado a atelectasias pasivas basales. Bandas atelectasicas en el lóbulo medio y língula No se identifican imágenes de condensación. Opacidad nodular de base pleural de 6 mm en el LSI, inespecífica. Esqueleto torácico sin lesiones traumáticas ni infiltrativas evidentes.

IMPRESIÓN:
Examen sin evidencias de tromboembolismo pulmonar. Derrame pleural derecho. Bandas atelectásicas.